TC de tórax
Hallazgos: Vía aérea central permeable. Pulmones adecuadamente insuflados. No se observan focos de condensación. Escasos nódulos sólidos de hasta 3 mm, p.ej. en lóbulo medio (imágenes 203 y 210) y en la periferia del lóbulo inferior izquierdo (imagen 277), inespecíficos. Nódulo poligonal pericisural en lóbulo inferior derecho con aspecto de linfonodo. No se observa derrame pleural ni neumotórax. Corazón de tamaño normal, sin derrame pericárdico. Grandes vasos mediastinicos de trayecto y calibre normales. No se observan adenopatías mediastinicas ni axilares. Esqueleto torácico sin evidencias de lesiones infiltrativas ni traumáticas.
Impresión: Estudio sin hallazgos patológicos significativos.